TC DE TÓRAX
DESCRIPCIÓN DE HALLAZGOS: Árbol tráqueo-bronquial principal permeable. Grandes vasos mediastínicos de trayecto y calibre normal. Ateromatosis aórtica. Pulmones bien insuflados. Opacidades en árbol en brote en segmento anterior del lobulo superior derecho y segmentos superior y algunos basales del lóbulo inferior derecho, asociados a pequeñas opacidades en vidrio esmerilado. Pequeño foco de condensación lobulillar en língula. Nódulo solido de 7 mm en segmento basal posterior izquierdo y otros pequeños nódulos pulmonares bilaterales menores de 4 mm de diametro. No se observa derrame pleural. Linfonodos mediastínicos de hasta 8 mm , algunos de ellos totalmente calcificados. Corazón de tamaño normal.
IMPRESIÓN DIAGNÓSTICA: Las opacidades pulmonares descritos son compatibles con una bronquiolitis infecciosa. Nódulos pulmonares de aspecto indeterminado. Ateromatosis aortica.